Tomografía computada de tórax

Hallazgos:
Tráquea y bronquios principales de calibre y trayecto conservado. Se observa tubo endotraqueal, cuyo extremo distal se ubica inmediatamente por sobre la carina. Esófago con sonda enteral en su interior, cuyo extremo distal visible se encuentra a nivel de estómago. Catéter venoso central con extremo distal ubicado en vena cava superior. Tubo de drenaje a derecha, cuyo extremo distal se ubica en vértice y pared posterior no guardando relación con colección pleural, enfisema de los planos subcutáneos de pared tóracica a nivel de salida de tubo. Aorta de calibre normal. Vasos supraaórticos de configuración habitual. Arteria pulmonar de calibre conservado, identificándose permeable hasta sus ramas segmentarias. Linfonodos mediastínicos mayores de hasta 13 mms., probablemente reactivos. Silueta cardiaca aumentada de tamaño, sin imágenes sugerentes de derrame pericárdico. Campos pulmonares presentan extensas áreas de vidrio esmerilado, engrosamiento peri hiliar y septal, mayor a izquierda, en cuya base además existen focos de relleno alveolar y derrame pleural en moderada cuantía. Enfisema paraseptal en ápice derecho. Derrame pleural derecho, con contenido denso, que impresiona tabicado, con burbujas en su interior y nivel hidro aéreo, no identificándose clara comunicación con muñón de bronquio inferior.

Impresión diagnóstica:
Pio-neumo tórax derecho, no evidenciándose trayecto fistuloso. Opacidades bilaterales difusas compatibles con distress respiratorio. Drenaje pleural derecho en situación no funcional.